TC de tórax
Hallazgos: Examen técnicamente adecuado, con buena opacificación de la arteria pulmonar y sus ramas. No se observan defectos de llene en el árbol arterial pulmonar compatibles con trombos. Tronco de la arteria pulmonar de 26 mm de diámetro. Cámaras cardiacas de tamaño conservado, con relación VD/VI < 1. Grandes vasos mediastínicos de calibre conservado. Placas ateromatosas calcificadas en aorta y en algunos vasos supraaórticos. No se observan linfonodos mediastínicos aumentados de tamaño. Superficies pleurales y pericardio sin alteraciones. Árbol traqueo-bronquial principal permeable. Pulmones sin imágenes de condensación ni nódulos mayores de 5 mm. Bandas atelectásicas bibasales. Esqueleto torácico sin lesiones infiltrativas ni destructivas evidentes. Cambios post quirúrgicos de gastrectomía parcial con gastroentero anastomosis, evaluable parcialmente en este no estudio dirigido.
Impresión: Examen sin evidencias de tromboembolismo pulmonar. Ateromatosis aórtica y de vasos supraaórticos.